INFORME DE TC DE TÓRAX
HALLAZGOS: Vía aérea traqueo-bronqueal permeable. En el lóbulo superior izquierdo se observa un nódulo pulmonar de 10 mm de contorno mal definido y con broncograma, que no estaba presente en el estudio anterior En lóbulo inferior derecho (imagen 94) imagen nodular sólida de 4 mm promedio. Pleura adyacente a lóbulo inferior derecho (imagen 92) se observa imagen fusiforme de 3 mm. de grosor. Superficie pericárdica sin alteraciones. Corazón de tamaño normal. Grandes vasos mediastínicos de trayecto y calibre normales. El tronco de de la arteria pulmonar mide 25 mm y la aorta ascendente mide 35 mm. Linfonodo subcarinal aumentado de tamaño, sin cambios al comparar con estudio anterior. No se observan evidentes adenopatías hiliares. Lesiones degenerativas de columna en segmentos torácicos. Reservorio de quimioterapia proyectado en pared torácica izquierda.
IMPRESIÓN: Nódulo pulmonar izquierdo de naturaleza indeterminada. ¿Inflamatorio? Se sugiere control. Leve engrosamiento focal pleural derecho. Linfonodo subcarinal aumentado de tamaño, sin cambios.